TOMOGRAFÍA COMPUTADA DE TÓRAX

HALLAZGOS:
No se cuenta con antecedentes en la orden médica ni con exámenes previos. Hallazgos. Vía aérea principal permeable. No se observa focos de condensación ni derrame pleural. Tenue opacidad en vidrio esmerilado en la periferia del segmento lateral del lóbulo medio. Pequeño nódulo calcificado a 2 mm en segmento apical de lóbulo superior derecho, benigno. Nódulo subsólido de 5 mm en el segmento superior del lóbulo inferior izquierdo (imagen 87). Grandes vasos mediastínicos de calibre normal. Corazón de tamaño normal. Linfonodos mediastínicos menores de 10 mm. No se visualiza la glándula tiroides. Aumento de densidad del tejido adiposo del lecho tiroideo, posiblemente cambios postquirúrgicos. Esqueleto torácico sin lesiones destructivas.

IMPRESIÓN:
Nódulo subsólido en el lóbulo inferior izquierdo de naturaleza indeterminada. Opacidad en vidrio esmerilado en el lóbulo medio, posiblemente de origen inflamatorio.